Tomografía computada de tórax
Hallazgos: Examen técnicamente adecuado, con buena opacificación de la arteria pulmonar y sus ramas. No se observan defectos de llene en el árbol arterial pulmonar compatibles con trombos. Tronco de la arteria pulmonar de 28 mm de diámetro. Cámaras cardiacas de tamaño conservado, con relación VD/VI < 1. Escasa ateromatosis calcificada del arco aórtico, aorta descendente, vasos supraaórticos y arterias coronarias, sin cambios. No se observan adenopatías mediastínicas. Linfonodos hiliares bilaterales de hasta 6 mm, inespecíficos, sin cambios. Se ha agregado leve a moderado derrame pleural bilateral, mayor derecha. Pericardio sin alteraciones. Árbol traqueo-bronquial principal permeable. Leve engrosamiento difuso de las paredes bronquiales, sin cambios. Pulmones sin imágenes de condensación. Desaparición de las opacidades en vidrio esmerilado descritas en el examen previo. Leve enfisema centro lobulillar en los lóbulos superiores. Incontables lesiones líticas y escleróticas que compromete difusamente en el esqueleto torácico, sin cambios significativos.
Impresión: Examen sin evidencias de tromboembolismo pulmonar. Leve a moderado derrame pleural bilateral, mayor derecha. Atelectasias subsegmentarias bibasales. Leve enfisema pulmonar. Ateromatosis aortocoronaria. Múltiples lesiones óseas de esqueleto torácico, de aspecto secundario, sin cambios.